TC de tórax

Descripción de hallazgos:
Árbol traqueo bronquial principal permeable. No se observa imágenes de condensación ni nódulos pulmonares. Cambios de aspecto postquirúrgico del lóbulo medio y lóbulo inferior derecho. Persiste pequeña hernia pulmonar del lóbulo medio. Superficies pleurales normales, sin derrame. Grandes vasos mediastínicos permeables y de calibre normal. Se ha retirado reservorio de quimioterapia pectoral derecho pero se mantiene catéter con extremo distal en aurícula derecha. Corazón de tamaño normal. No se observa derrame pericárdico. Linfonodos hiliares y mediastínicos de tamaño normal. No se observa lesiones óseas infiltrativas. Lesión ósea en borde lateral derecho del cuerpo vertebral de T1, de márgenes escleróticos, sin cambios.

Impresión:
Sin evidencia de diseminación torácica.